Tomografía computada de tórax
Hallazgos: Arbol traqueo bronquial principal permeable. Parenquima pulmonar de estructura conservada, sin focos de condensacion. Al comparar con examen anterior han aumentado de tamaño dos nódulos, basal anterior derecho de 11 mm (medía 8 mm) y otro en el mismo segmento de 5 mm (medía 2 mm). El resto de los nódulos no presentan cambios. Las adenopatías hiliares derechas y mediastínica (subcarinal) han aumentado de tamaño. Ocupación mucosa de bronquios de segmentos basal anterior y basal medial. Superficies pleurales sin alteraciones. Grandes vasos mediastinicos de calibre normal. Corazon de tamaño normal. Pericardio sin alteraciones. En este control se han hecho evidentes lesiones liticas en cuerpos vertebrales de T4, T9 , T10 y escapular izquierda.
Impresión: Aumento de tamaño de dos nódulos pulmonares derechos. Aumento de tamaño de adenopatías hiliares derechas y subcarinal. Lesiones óseas liticas compatibles con implantes secundarios.